Tomografía computada de tórax
Descripción de hallazgos: Engrosamiento con densidad de partes blandas del mediastino anterolateral derecho adyacente a aorta ascendente, AD y VD, que alcanza hasta 23 mm de espesor. Árbol traqueo bronquial principal permeable. Parénquima pulmonar sin imágenes de condensación ni nódulos mayores a 5 mm. Opacidad en banda retractil paramediastinica bilateral, de aspecto residual postradioterapia. Corazón de tamaño normal Grandes vasos mediastínicos de trayecto y calibre normal. No se observa derrame pleural. Esqueleto torácico sin evidencias de lesión ósea destructiva.
Impresión: Lesión mediastínica con las caracteristicas descritas, en el contexto sugiere un cuadro linfoproliferativo, se sugiere comparar con estudios previos.